Informe de TC de tórax

Descripción de hallazgos:
Árbol traqueo-bronquial principal permeable. No se observan imágenes de condensación. Opacidad basal derecha de aspecto atelectásico. Nódulo sólido de 5 mm en segmento basal lateral del lóbulo inferior izquierdo (imagen 212), sin cambios. Nódulo de 2 mm en segmento superior del lóbulo inferior izquierdo (imagen 145). Nódulo sólido de 4 mm en segmento superior del lóbulo inferior derecho (imagen 159), sin cambios. Leve engrosamiento pleural apical bilateral que impresiona residual. Corazón de tamaño normal. No se observa derrame pericárdico. Grandes vasos mediastínicos de calibre y trayecto normal. No se observan linfonodos mediastínicos aumentados de tamaño. Tiroides de aspecto normal. Lesiones escleróticas en cuerpo vertebral de T1 y T10 y pedículo derecho de T11 y en arco costal lateral derecho de la 6° y 9° costilla, esta última con reacción periostica. Reservorio de quimioterapia en región pectoral derecha con extremo distal en vena cava superior.

Impresión:
Pequeños nódulos pulmonares bilaterales sin cambios. Lesiones escleróticas óseas compatibles con metástasis.